Hallazgos: Árbol traqueo-bronquial principal permeable. No se identifican focos de condensación. Persiste de similar tamaño el nódulo del segmento basal lateral del lóbulo inferior izquierdo (imagen 195), actualmente mide 6 mm. La opacidad nodular en vidrio esmerilado del segmento lateral del lóbulo medio (imagen 176), no muestra cambios. Se han resuelto las restantes opacidades nodulares en segmento posterior del lóbulo inferior derecho y de la língula. No han aparecido focos de condensación ni nódulos. Superficie pleural y pericardio sin alteraciones. Corazón de tamaño normal. Calcificaciones en vasos coronarios izquierdos. Grandes vasos mediastínicos de trayecto y calibre normales, con algunas placas ateromatosas calcificadas aórticas y en arteria subclavia izquierda. Esqueleto torácico sin lesiones infiltrativas evidentes. Bloque vertebral C6 - C7. Persisten las lesiones focales hepáticas ya conocidas en estudio RM, compatibles con implantes secundario. Catéter de quimioterapia en región pectoral derecha, con catéter con extremo distal en vena cava superior.
Impresión: Nódulo sólido en segmento basal lateral izquierdo, de aspecto indeterminado, sin cambios. Opacidad nodular en vidrio esmerilado en lóbulo medio persistente, sin cambios. Resolución de los restantes nódulos visualizados en estudio previo. Resto sin cambios.